Hallazgos:
Árbol traqueo bronquial principal permeable. Pulmones sin imágenes de condensación ni nódulos sospechosos. Nódulos calcificados bilaterales, benignos. Engrosamiento septal inter e intralobulillar bilateral, de distribución periférica, mayor hacia las bases, asociado a mínimas bronquiolectasias por tracción. No se observa panal. Superficies pleurales y pericardio sin alteraciones. Corazón de tamaño normal. Ateromatosis cálcica de arterias coronarias. Grandes vasos mediastínicos de trayecto y calibre normales. Linfonodos mediastínicos paraaórticos, paratraqueales y subcarinales de hasta 10 mm. Linfonodos paracardíacos derechos de 8 y 10 mm. Esqueleto torácico sin lesiones traumáticas ni destructivas.

Impresión:
Sin evidencia de diseminación torácica. Signos de enfermedad pulmonar intersticial, con mínimos elementos de fibrosis. Ateromatosis coronaria.